Tomografía computada de tórax
Hallazgos: Se obtuvo buena representación del tronco y las ramas de la arteria pulmonar. No se observan defectos de llenado sugerentes de trombos. Calibre del tronco de la arteria pulmonar alcanza 2,4 cm. La relación entre el diámetro del ventrículo derecho y el ventrículo izquierdo es menor a 1. No se observa derrame pericárdico ni derrame pleural. Leves atelectasias basales subsegmentarias. No se identifica focos de condensación. El calibre de las arterias bronquiales se encuentra dentro de lo normal.
Impresión diagnóstica: Examen negativo para TEP.